Informe de TC de tórax
Hallazgos: Árbol traqueo bronquial principal permeable. Insuflación pulmonar adecuada. Pequeño nódulo de atenuación mixta en el segmento superior del lóbulo inferior derecho de aproximadamente 7 mm. de diámetro. Finas densidades lineales de aspecto residual en el segmento lingular inferior y en el segmento basal antero medial del lóbulo inferior izquierdo. Cámaras cardíacas de tamaño normal. Abundantes placas calcificadas en las arterias coronarias. Placas calcificadas en arco aórtico y en ramas supra aórticas. La aorta ascendente presenta sólo algunas placas calcificadas cercanas al origen de las arterias coronarias.
Impresión: Ateromatosis cálcica aórtica y coronaria. Nódulo mixto (con componente en vidrio esmerilado y componente sólido) de 7 mm. de diámetro en el lóbulo inferior izquierdo. Se sugiere control precoz (1 mes) si persistiera considerarlo como nódulo sospechoso de malignidad.